DESCRIPCIÓN DE HALLAZGOS: Árbol traqueo-bronquial principal permeable. Pulmones adecuadamente insuflados, sin imágenes de condensación. Persisten los numerosos nódulos pulmonares bilaterales, algunos de ellos con un diámetro discretamente mayor que en el estudio anterior, de no más de 1 mm. P.ej. un nódulo del lóbulo inferior izquierdo que medía 4 mm, mide 5 mm en este control (imagen 200). No han aparecido nuevos nódulos. Bandas atelectásicas en el lóbulo inferior izquierdo. Leve enfisema centrolobulillar bilateral. Superficies pleurales sin alteraciones. Corazón de tamaño normal. Escaso derrame pericárdico. Leve dilatación de arterias bronquiales, sin cambios. Grandes vasos mediastínicos sin variaciones. Ateromatosis cálcica aórtica. No se observan linfonodos mediastínicos aumentados de tamaño. Esqueleto torácico sin lesiones infiltrativas. Cambios degenerativos de la columna dorsal. Reservorio de quimioterapia en pectoral derecho, con extremo del catéter en la vena cava superior. Pequeño nódulo hipodenso tiroideo derecho, sin cambios. Hernia diafragmática posterior izquierda con contenido adiposo, sin signos de complicación.
IMPRESIÓN DIAGNÓSTICA: Pequeños nódulos pulmonares bilaterales, algunas con discreto mayor diámetro que en el estudio anterior. Enfisema pulmonar leve. Escaso derrame pericárdico. Ateromatosis aórtica.